Hallazgos: Se obtiene adecuado contraste de arteria pulmonar y sus ramas segmentarias. Arteria pulmonar y sus ramas lobares y segmentarias permeables, de calibre y trayecto conservados, sin imágenes intraluminales sugerentes de trombos. La arteria pulmonar tiene un diámetro de 22 mm y la relación ventrículo derecho, ventrículo izquierdo es menor a 1. Aorta torácica y vasos supra aorticos principales de calibres normales y permeables. No observo linfonodos mediastinicos aumentados de tamaño. Parenquima pulmonar sin masas ni condensaciones. Tráquea y bronquios principales permeables.
Impresión: Exámen sin signos actuales de TEP.